Hallazgos: Tráquea y bronquios principales permeables. Vasos mediastínicos de calibre y trayecto conservados. Calcificaciones marginales en aorta y coronarias. Nódulo de 4 mm en lóbulo superior derecho, triangular y de base pleural (imagen 90) con características de linfonodo típico. Leve enfisema pulmonar heterogéneo de distribución preferente centrolobulillar y paraseptal, predominio en lóbulos superiores. No se observa derrame pleural. Corazón de tamaño conservado. No se observa derrame pericárdico. Acuñamiento anterior y esclerosis del cuerpo vertebrales T10 y T11.
Impresión diagnóstica: Leve enfisema pulmonar. Nódulo pulmonar de aspecto benigno. Flexuras flexo compresivas dorsales bajas no recientes.